TOMOGRAFÍA COMPUTADA DE TÓRAX
HALLAZGOS: Tráquea y bronquios principales permeables. Pulmones poco insuflados con bandas de atelectasia pasiva en el lóbulo inferior derecho. Tenues opacidades en vidrio esmerilado de los segmentos basales del lóbulo inferior derecho, mal delimitadas. Pericardio fino, sin derrame. Clips quirúrgicos en el plano pleural a nivel de la vertiente medial del campo derecho. No observo lesión pleural a izquierda. No hay adenopatías mediastínicas. Leve calcificación de arterias coronarias. Aorta torácica y arteria pulmonar de calibres normales.
IMPRESIÓN DIAGNÓSTICA: Bandas atelectásicas, y tenues opacidades en vidrio esmerilado en el lóbulo inferior derecho, posiblemente residuales. Cambios postquirúrgicos del plano pleural a derecha, no se demostró evidencia de recidiva.